Tomografía computada de tórax

Hallazgos:
Tráquea y bronquios principales permeables. No se observan focos de consolidación pulmonar. No se observan nódulos pulmonares mayores de 3 Mm. En el espesor de la cisura mayor izquierda se observa pequeño nódulo de aproximadamente 2 mm de bordes poligonales compatibles con linfonodo intercisural (imagen 144). Persisten las opacidades lineales y algunas nodulares subpleurales en la regiones superiores, mayor a derecha, sin cambios al comparar con estudio anterior. Superficie pleural y pericárdica sin alteraciones. Grandes vasos mediatínicos de grosor y trayecto normales. Placas ateromatosis aorticas calcificadas. Corazón de tamaño normal. No se observan linfonodos aumentados de tamaño. Cambio degenerativos en columna dorsal. No se observan lesiones traumáticas ni infiltrativas en esqueleto torácico. Calcificaciones en el espesor del tejido mamario, inespecíficas.

Impresión:
Opacidades parenquimatosas subpleurales superiores bilaterales que puede corresponder a lesiones residuales o eventualmente una enfermedad intersticial inicial.